TC de tórax
Hallazgos: Árbol tráqueo-bronquial principal permeable. Grandes vasos mediastínicos de trayecto y calibre normal. Pulmones bien insuflados, sin sombras de condensación ni nódulos. No se observa derrame pleural. No se observa linfonodos mediastínicos aumentados de tamaño. Corazón de tamaño normal. Pequeñas burbujas de gas subcutáneo en la región pectoral superior izquierda.
Impresión: Examen sin evidencias de diseminación intratorácica de su enfermedad de base.